Antecedentes: Síndrome febril sin foco. VIH. Se cuenta con tomografía de octubre del 2017 para comparar
Descripción de hallazgos: Tráquea y bronquios permeables. Banda atelectásicas subsegmentarias en el lóbulo inferior derecho. No se observan focos de condensación. Escasas opacidades peribronquiales bilaterales de aspecto inflamatorio, residuales del proceso inflamatorio visualizado en el estudio anterior. Superficies pleurales sin engrosamientos o derrame. Aorta torácica de trayecto y calibre conservado. Tronco de la arteria pulmonar de calibre normal. Vía venosa con extremo en vena cava superior. Corazón de tamaño normal. No se observan adenopatías hiliares o mediastínicas. Adenopatías cervicales inferiores izquierdas de hasta 14 mm en el eje mayor y linfonodos axilares bilaterales aumentados de tamaño de hasta 18 mm a derecha, sin cambios al comparar con estudio anterior Estructura ósea sin lesiones destructivas o infiltrativas.
Impresión diagnóstica: Escasas opacidades peribronquiales de aspecto inflamatorio, residuales. Adenopatías cervicales inferiores y axilares sin variaciones.